Informe de TC de tórax
Hallazgos: Corazón de tamaño y morfología conservada. La pared libre del ventrículo izquierdo mide 1.3 cm. No se observan imágenes sugerentes de trombos. La aorta ascendente mide 3.2 y la descendente 2.5 cm, medida a nivel de la bifurcación de la arteria pulmonar. Dominancia coronaria derecha. La coronaria derecha presenta un nacimiento anterior en su valva respectiva y es de calibre normal, en todo su trayecto, de ella nace la arteria descendente posterior y póstero lateral para el ventrículo izquierdo, ambas permeables. La arteria coronaria izquierda presenta un nacimiento póstero lateral izquierdo y tiene una longitud de 1.4 cm, trifurcándose en la arteria descendente anterior, circunfleja y un ramo intermedio. La arteria descendente anterior presenta algunas placas de ateroma, blandas, no significativas y no calcificadas. En la región distal, luego del nacimiento de una de las arterias diagonales, presenta un puente intramiocárdico. La arteria circunfleja de buen calibre, permeable, sin áreas de estenosis, da un ramo para la pared libre del ventrículo izquierdo, de buen calibre, permeable. Core de calcio = 0.
Impresión diagnóstica: Ateromatosis coronaria, no significativa. Puente miocárdico en arteria descendente anterior.